Tomografía computada de tórax
Hallazgos: Examen técnicamente adecuado, con buena opacificación de la arteria pulmonar y sus ramas. Defecto de llene de rama subsegmentaria del segmento lateral del lóbulo medio asociado a imagen de condensación periférica. Tronco de la arteria pulmonar de 26 mm de diámetro. Cámaras cardiacas de tamaño conservado, con relación VD/VI < 1. Grandes vasos mediastínicos sin alteraciones. No se observan linfonodos mediastínicos aumentados de tamaño. Superficies pleurales y pericardio sin alteraciones. Árbol traquebronquial principal permeable. Atelectasia subsegmentaria basal izquierda. Esqueleto torácico sin lesiones.
Impresión diagnóstica: Tromboembolismo pulmonar derecho, sin signos de sobrecarga asociado a imágenes de infarto pulmonar a distal.